Hallazgos:
Leve artefacto de movimiento respiratorio. Adecuado contraste de arteria pulmonar y ramas principales. No se observa defectos de llene sugerente de trombos. Tronco de la arteria pulmonar de calibre normal. Corazón de tamaño normal, con relación VD - VI menor a 1. Aorta torácica de calibre normal. Linfonodos mediastínicos de hasta 11 mm. Tubo traqueal con extremo a 48 mm de la carina. Secreciones en lumen de la tráquea y bronquio fuente izquierdo, que se extienden a los bronquios segmentarios del lóbulo superior y bronquio lobar inferior, obstruyendo casi completamente el lumen de estos últimos. Condensación y atelectasia parcial de los lóbulos inferiores y língula. Opacidades en vidrio esmerilado peribroncovasculares de distribución en parche en los lóbulos superiores y lóbulo inferior derecho. Derrame pleural laminar bilateral. Nódulo hipodenso tiroideo derecho de 8 mm. Sonda enteral con extremo en estómago.

Impresión:
Examen sin evidencias de tromboembolismo pulmonar. Condensación y atelectasia parcial de los lóbulos inferiores y língula, con signos de obstrucción bronquial a izquierda por secreciones. Opacidades en vidrio esmerilado pulmonares bilaterales, posiblemente de naturaleza inflamatoria-infecciosa. Derrame pleural laminar bilateral.